Informe de TC de tórax
Descripción de hallazgos: Árbol traqueo-bronquial principal permeable. No se observa imágenes de condensación ni nódulos sospechosos. Superficies pleurales y pericardio sin alteraciones. Corazón de tamaño normal. Grandes vasos mediastínicos de calibre y trayecto conservados. Algunas placas de ateroma hipodensas parietales aórticas. No se observa linfonodos mediastínicos aumentado de tamaño. Esqueleto torácico sin lesiones infiltrativas ni destructivas.
Impresión: Ateromatosis aórtica.